Hallazgos: Tráquea y bronquios principales permeables. Tubo endotraqueal a 50 mm de la carina. Secreciones en bronquios fuentes, mayor a derecha, con extensión a bronquios segmentarios. Sonda de alimentación con extremo distal en cavidad gástrica. Ha disminuido de forma significativa la condensación - atelectasia del lóbulo inferior izquierdo y la atelectasia lingular. Persiste el patrón micronodular bilateral sin variaciones significativas. Ha aparecido una atelectasia - condensación del segmento lateral del lóbulo medio y del lóbulo inferior derecho. Leve disminución del derrame pleural loculado a derecha. Se ha retirado el tubo de drenaje pleural izquierda de inserción posterior. Leve disminución del derrame pleural loculado a izquierda, con contenido espontáneamente hiperdenso, sugerente de contenido hemático y ha aumentado el contenido de burbujas de aire en su espesor. El lóculo de mayor tamaño del lóbulo superior ha disminuido de forma significativa. Ha disminuido de de forma significativa el hematoma de las partes blandas de la pared torácica a izquierda. Persiste un mínimo derrame pericárdico. Fracturas de los arcos costales posteriores de la sexta y séptima costillas izquierdas sin cambios significativos. Se ha instalado catéter venoso central yugular derecho con extremo distal en aurícula derecha. Leve cantidad de líquido peritoneal perihepático y periesplénico. Resto del estudio sin variaciones significativas.